INFORME DE TC DE TÓRAX

DESCRIPCIÓN DE HALLAZGOS:
Árbol tráqueo bronquial principal permeable. Pulmones regularmente insuflados. No se observa focos de condensación. Nódulos calcificados en ambos campos, sin cambios. Nódulo menor a 3 mm, en el segmento basal posterior del lóbulo inferior izquierdo, sin cambios. (imagen 130). Opacidades lineales de aspecto cicatricial en ambos lóbulos superiores, sin cambios. Banda atelectásica subsegmentaria basal izquierda. Quistes pulmonares aislados bilaterales de hasta 14 mm. Superficies pleurales sin alteraciones. Corazón de tamaño normal. Pericardio sin alteraciones. Grandes vasos mediastínicos de trayecto y calibre conservados. Placas de ateromas calcificadas aórticas, en el origen de la arteria subclavia izquierda y coronarias. Linfonodos mediastínicos aumentados de tamaño sin cambios significativos respecto a estudio previo. Linfonodos supraclaviculares izquierdos sin cambios. Esqueleto torácico sin lesiones destructivas.

IMPRESIÓN:
Linfonodos mediastínicos y supraclaviculares izquierdos, sin cambios significativos respecto a estudio previo. Nódulos pulmonares bilaterales de aspecto benigno. Bandas lineales biapicales de aspecto cicatricial, sin cambios.